TC de tórax

Descripción de hallazgos:
Examen técnicamente adecuado, con buena opacificación de la arteria pulmonar y sus ramas. Defecto de llene arterial central segmentario basal posterior derecho, con escaso llene hacia distal. No se observan otros defectos de llene en el árbol arterial pulmonar compatibles con trombos. Tronco de la arteria pulmonar de 23 mm de diámetro. Cardiomegalia global, con relación VD/VI < 1. Con electrodos de marcapasos en ventrículo y aurícula derecha. Ateromatosis coronaria. Grandes vasos mediastínicos sin alteraciones. Ateromatosis aórtica y vasos supraaórticos. Linfonodos paratraqueales inferiores bilaterales y subcarinales de hasta 11 mm, similares al estudio previo. Moderado derrame pleural derecho, de similar cuantía. Pericardio sin alteraciones. Árbol traqueo-bronquial principal permeable. Foco de condensación basal posterior derecho. Engrosamiento septal difuso y opacidades en vidrio esmerilado de predominio derecho, de menor cuantía que en estudio previo. Numerosas atelectasias subsegmentarias bibasales mayores a derecha. Leve enfisema paraseptal de predominio derecho, sin cambios. Esqueleto torácico sin lesiones de aspecto agresivo.. En la porción visible del abdomen se identifica aumento de tamaño del bazo en su eje axial, mide 128 mm.

Impresión:
Tromboembolismo pulmonar agudo segmentario basal posterior derecho, sin signos de sobrecarga ventricular derecha. Asociado a un foco de condensación de base pleural que pudiera corresponder a infarto pulmonar. Moderado derrame pleural derecho, asociado a signos de congestión pulmonar, de menor cuantía. Cardiomegalia global. Adenopatías mediastínicas, inespecíficas, sin cambios. Ateromatosis aortocoronaria. Leve enfisema pulmonar. Esplenomegalia.